Informe de TC de tórax
Descripción de hallazgos: Árbol traqueo-bronquial principal permeable. Pulmones sin imágenes de condensación. Pequeños nódulos pulmonares bilaterales calcificados, benignos. Nódulo de 4 mm en el segmento apicoposterior de lóbulo superior izquierdo (imagen 65) y otros pequeños nódulos no mayores de 5 mm. Superficies pleurales y pericárdica sin alteraciones. Corazón de tamaño normal. Grandes vasos mediastínicos de trayecto y calibre normales. No se observa linfonodos mediastínicos aumentados de tamaño. Esqueleto torácico sin lesiones infiltrativas evidentes. Discreto acuñamiento anterior de cuerpos vertebrales dorsales bajos.
Impresión: Pequeños nódulos pulmonares de naturaleza indeterminada.